Descripción de hallazgos:
Se logra adecuado contraste a nivel de arteria pulmonar y ramas segmentarias. No se observan defectos de llene sugerentes de trombos. Arteria pulmonar a nivel de la bifurcación de calibre normal, mide 23mm. Cámaras cardiacas de tamaño normal, sin desviación de septo y con relación VD/VI menor a 1. Árbol tráqueo-bronquial principal permeable. Engrosamiento de las paredes bronquiales y escasa secreción en el lumen de la traquea. Grandes vasos mediastínicos de trayecto y calibre normal. Placas ateromatosas calcificadas en aorta y arterias coronarias. Pulmones bien insuflados, sin imágenes de condensación ni nódulos. No se observa derrame pleural. No se observa linfonodos mediastínicos aumentados de tamaño.

Impresión diagnóstica:
Examen negativo para tromboembolismo pulmonar. Ateromatosis calcica de la aorta y arterias coronarias. Alteración difusa de la vía aérea.